Tomografía computada de tórax
Hallazgos: Vía venosa central izquierda, con extremo distal en vena cava superior. Árbol traqueo-bronquial principal permeable. Tenues opacidades en vidrio esmerilado en lóbulo medio derecho asociado extenso engrosamiento septal interlobulillar bilateral, mayor a izquierda, de predominio apical, lingular inferior y en segmentos basales izquierdos, ya visible en examenes previos y que ha aumentado de cuantía. Derrame pleural moderado a derecha, se observan además pequeños derrames loculados asociados a realce de la pleura, a derecha postero medial de 57 x 18 mm y a izquierda cisural de 49 x 15 mm y postero medial de 28 x 17 mm. Pequeño foco de condensación basal posterior izquierdo. Corazón de tamaño normal. Leve derrame pericardico. Grandes vasos mediastínicos de trayecto y calibre normales. No se observan linfonodos mediastínicos aumentados de tamaño. Tubo de drenaje pleural que ingresa por hemitórax inferior derecho con extremo distal adyacente al margen medial del lóbulo basal posterior derecho. En cortes abdominales se observa extensa ascitis asociado engrosamiento nodular del peritoneo, ya descrito en exámenes previos.
Impresión diagnóstica: Extenso engrosamiento septal interlobulillar bilateral, mayor a izquierda, sugerente de linfangitis carcinomatosa. Derrame pleural moderado derecho y pequeños derrames loculados bilaterales, según lo descrito. Pequeño foco de condensación basal posterior izquierdo. Leve derrame pericardico. Ascitis severa asociado engrosamiento nodular del peritoneo, compatible con carcinomatosis peritoneal, ya descrita en exámenes previos.